TOMOGRAFÍA COMPUTADA DE TÓRAX
HALLAZGOS: Tráquea y bronquios principales permeables. Tractos pleuroparenquimatosos de aspecto residual en ambos vértices. No observo imagen de condensación, ni masas pulmonares. Corazón y vasos del mediastino de calibre y trayecto normal, pequeña hernia hiatal por deslizamiento. No observo linfoadenopatías hiliares ni mediastínicas. No se demostró lesiones óseas destructivas.
IMPRESIÓN: Sin hallazgos de significado patológico.